Hallazgos: Árbol traqueo-bronquial principal permeable, de paredes levemente engrosadas. Discreta dilatación bronquial basal izquierda. Pulmones adecuadamente insuflados, no se observa imágenes de condensación. Nódulo en vidrio esmerilado en el segmento apical del lóbulo superior derecho de 7 mm (72). Opacidad focal multiquística de paredes finas, de aproximadamente 12 mm en el mismo segmento (imagen 67). Pequeños nódulos pulmonares calcificados bilaterales, benignos. Superficies pleurales y pericardio sin alteraciones. Corazón de tamaño aumentado. Calcificación del anillo mitral y de las arterias coronarias. Grandes vasos mediastínicos de trayecto y calibre normal. Calcificaciones parietales aórticas. Adenopatía de 13 mm en el grupo retrotraqueal y de 10 mm a nivel paratraqueal inferior derecho. Calcificación de algunos linfonodos mediastínicos e hiliares derechos. No se observa lesiones óseas traumáticas ni destructivas del esqueleto torácico. Hernia hiatal por deslizamiento. Signos de daño hepático crónico.
Impresión: Nódulo en vidrio esmerilado y opacidad focal quística en el lóbulo superior derecho, de naturaleza indeterminada. Se sugiere controlar en 6 a 12 meses. Adenopatías mediastínicas, inespecíficas. Cardiomegalia. Ateromatosis aortocoronaria. Hernia hiatal. Signos de daño hepático crónico.